Tomografía computada de tórax
Descripción de hallazgos: No se observan defectos de llenado en la circulación arterial pulmonar compatibles con trombos. Tronco de la arteria pulmonar mide 24 mm de diámetro. Cámaras cardiacas de tamaño conservado, con relación VD/VI < 1. Ateromatosis de arterias coronarias y calcificaciones en los velos de la válvula aórtica. No se observa trombos intracavitarios. Aorta de calibre normal, permeable, con ateromatosis cálcica, así como en los troncos supraaórticos. Signos de trombosis crónica del segmento intratorácico de la vena yugular interna y de la vena braquiocefálica derechas, manifestados por disminución de calibre y desarrollo de abundantes colaterales en el mediastino y de la pared torácica, especialmente a derecha, que drenan en la vena cava superior a través del sistema de la vena ácigos y también hacia la vena cava inferior a través de venas lumbares, frénicas intercostales y epigástricas. Catéter doble lumen yugular derecho con extremo distal en la unión cavoatrial superior. Vena cava superior, venas subclavias, yugular interna izquierda e innominada permeables y de calibre normal. Árbol traqueo-bronquial principal permeable. Pulmones sin imágenes de condensación ni nódulos de aspecto sospechoso. Imágenes lineales en el lóbulo inferior izquierdo, asociadas a calcificaciones puntiformes y leve dilatación bronquiolar. Cisura accesoria como variante anatómica en el lóbulo superior izquierdo. Derrame pleural izquierdo de leve cuantía. Escaso derrame pericárdico. No se observa linfonodos mediastínicos aumentados de tamaño. Esqueleto torácico sin lesiones de aspecto agresivo. Cambios degenerativos de la columna dorsal.
Impresión diagnóstica: Signos de trombosis venosa crónica yugular interna y braquiocefálica derecha, según lo descrito. Derrame pleural izquierdo y pericárdico de leve cuantía. Ateromatosis aortocoronaria.